TC DE TÓRAX
DESCRIPCIÓN DE HALLAZGOS: Vía aérea central permeable. Mínimo enfisema pulmonar. Múltiples opacidades pulmonares de patrón lineal, algunas ramificadas, que se distribuyen en ambos campos con predominio en lóbulo superior derecho. No observo masas pulmonares. Adenopatías paratraqueales derechas de hasta 16 mm, adenopatía hiliar derecha de 10 mm. No hay derrame pleural ni derrame pericárdico. Compromiso difuso del esqueleto visible caracterizado por lesiones escleróticas.
IMPRESIÓN: Múltiples opacidades pulmonares sugerentes de patología de vía aérea, probablemente bronquiolitis exudativa asociada a broncoceles. Extenso compromiso metastásico oseo difuso. Adenopatías mediastínicas.